TC de tórax

Descripción de hallazgos:
Vía aérea principal permeable, con leve engrosamiento parietal bronquial. No se identifica focos de condensación ni nódulos sospechosos. Leve enfisema pulmonar paraseptal. Imagen nodular cavitada de 6 mm de diámetro en el segmento basal posterior del lóbulo inferior derecho. Grandes vasos mediastínicos son de trayecto y calibre normal. Tronco arterial pulmonar de 27 mm. Calcificaciones parietales de aorta descendente y coronaria izquierda. No se identifica derrame pleural ni pericárdico. No se observa linfonodos mediastínicos ni hiliares aumentados de tamaño. Esqueleto torácico sin lesiones óseas traumáticas ni destructivas.

Impresión:
Leve enfisema pulmonar. Nódulo pulmonar del lóbulo inferior derecho, de naturaleza indeterminada. Se sugiere controlar en 6-12 meses. Ateromatosis aórtica y coronaria.